TC de tórax

Hallazgos:
Artefacto movimiento lo que limita la calidad estudio, en estas condiciones: Árbol traqueo-bronquial principal permeable. Múltiples nódulos pulmonares bilaterales de distribución al azar, algunos de ellos cavitados, el de mayor tamaño en el segmento ápico posterior, mide 22 mm (imagen 85). No se observan imágenes de condensación. Superficies pleurales y pericardio sin alteraciones. Cardiomegalia global. Grandes vasos mediastínicos de trayecto y calibre normales. Placas de ateroma parcialmente calcificado del arco aórtico, vasos supraaórticos y arterias coronarias. Catéter yugular derecho extremo distal en vena cava superior. No se observan linfonodos mediastínicos aumentados de tamaño. Adenopatías axilares y pectorales bilaterales, la mayor izquierda de 19 mm. Secuelas de fracturas en el aspecto anterior del sexto y séptimo arco costal derechos.

Impresión diagnóstica:
Múltiples nódulos pulmonares bilaterales de distribución al azar, algunos de ellos cavitados, que pueden ser de origen neoplásico o infeccioso (émbolos sépticos). Cardiomegalia global. Adenopatías axilares y pectorales bilaterales.